Tomografía computada de tórax
Hallazgos: Tráquea y bronquios principales permeables. No observo nódulos pulmonares sospechosos. En el mediastino, el corazón y los grandes vasos presentan calibre y configuración normal, no hay derrame pleural ni pericárdico. Escasas placas pleurales calcificadas. Mínimo enfisema paraseptal de predominio en lóbulos superiores.
Impresión diagnóstica: Sin evidencias de diseminación torácica de primario conocido.